Tomografía computada de tórax

Hallazgos:
Árbol traqueobronquial principal permeable. Múltiples nódulos pulmonares bilaterales (al menos 28), de distinto tamaño, el más grande mide 20 mm (imagen 132) de distribución aleatoria, periféricos y peribroncovasculares, de bordes irregulares y espiculados, algunos con tenue halo de vidrio esmerilado (imagen 33, 91) y otros con excavación (imagen 67, 101, 157). En particular, una de lesiones ubicada en el segmento anterior del LSD oblitera la arteria pulmonar en segmento y otra anterior del lóbulo superior izquierdo contacta el pericardio. Foco de vidrio esmerilado que compromete el segmento apicoposterior de lóbulo superior izquierdo. Opacidades reticulares periféricas, de predominio posterior, con gradiente ápico basal, con aisladas bronquioloectasias por tracción en la base pulmonar derecha. No se observa panalización. Grandes vasos mediastínicos de calibre normal. Ateromatosis cálcica de vasos supraaórticos y aorta. Como variante anatómica la arteria carotida común izquierda se une el tronco braquiocefálico derecho. Corazón de tamaño normal, sin derrame pericárdico. No se observan linfonodos mediastínicos mayores a 10 mm. Lesion lítica en el cuerpo vertebral de T10. Años nódulos hipodensos tiroideos.

Impresión:
Múltiples nódulos pulmonares bilaterales, según lo descrito y lesión lítica del cuerpo vertebral T10, compatibles con metástasis. Foco de vidrio esmerilado en el lóbulo superior izquierdo, sugerente de hemorragia alveolar. Signos de enfermedad pulmonar intersticial con patrón indeterminado. Ateromatosis aortocoronaria.